Tomografía computada de tórax

Hallazgos:
Árbol traqueobronquial principal permeable. Se identifican focos de vidrio esmerilado que comprometen todos los lóbulos pulmonares de predominio hacia las bases, asociado a focos de condensación en los segmentos basal lateral y basal posterior del lóbulo inferior derecho y en segmento lateral del lóbulo medio, de distribución de predominio peribroncovascular. Nódulo pulmonar sólido que mide 9 mm en el segmento basal anteromedial del lóbulo inferior izquierdo (imagen 183) y nódulo subsólido de 9 mm en segmento anterior del lóbulo superior derecho (imagen 116). Engrosamiento nodular difuso de la pleura en forma bilateral, mayor a izquierda con nódulos de hasta 27 mm. No se observa derrame pleural ni pericárdico. Grandes vasos mediastínicos de trayecto calibre normal. Ateromatosis aórtica y coronaria. Corazón de tamaño aumentado, a expensas de la aurícula izquierda. Adenopatía paratraqueal inferior derecha de 13 mm y adenopatía axilar derecha de 8 mm. Lesión esclerótica en cuerpo vertebral L1 y del manubrio del esternón, que miden 11 y 23 mm respectivamente y lesión de bordes escleróticos en cuerpo vertebral T5 de 10 mm. Nódulo sólido retromamaria derecho de 41 mm. Nódulos tiroideos bilaterales. en los segmentos visibles del abdomen se identifica un nódulo suprarrenal derecho de 16 mm y colecistolitiasis calcificada

Impresión diagnóstica:
Focos de condensación y vidrio esmerilado que pueden estar en contexto de enfermedad inflamatoria infecciosa, con patrón indeterminado para COVID-19. Nódulo mamario derecho de aspecto neoplásico que puede corresponder al primario. Engrosamiento nodular difuso de la pleura de aspecto neoplásico y lesiones óseas que puede corresponder a implantes secundarios. Nódulos pulmonares y suprarrenal derecho de aspecto inespecífico. Adenopatía paratraqueal inferior y axilar derechas. Ateromatosis aórtica y coronaria. Nódulos tiroideos bilaterales. Colecistolitiasis.